TC de tórax

Antecedentes clínicos:
Dolor torácico.

Descripción de hallazgos:
En el territorio vascular pulmonar no se observan defectos de llene que sugieran trombos. El tronco de la arteria pulmonar de calibre conservado. Corazón de tamaño normal, sin signos de sobrecarga derecha. Aorta torácica de trayecto y calibre conservado. Placas de calcio en la pared aórtica. Linfonodos hiliares y mediastínicos normales. Hernia hiatal por deslizamiento con gran parte del estómago en el tórax. Tráquea y bronquios permeables. No se observan focos de condensación o nódulos sospechosos. Atelectasia cicatricial en el subsegmento posterior del lóbulo superior izquierdo con dilatación bronquial secundaria. Superficies pleurales normales. Estructura ósea sin lesiones destructivas o infiltrativas. En la pared torácica no se observan procesos expansivos o colecciones.

Impresión:
Examen sin hallazgos sugerentes tromboembolismo pulmonar. Hernia hiatal por deslizamiento. Cicatriz parenquimatosa en el lóbulo superior izquierdo.